TC DE TÓRAX
HALLAZGOS: Examen técnicamente adecuado, con buena opacificación de la arteria pulmonar y sus ramas. No se observan defectos de llene en el árbol arterial pulmonar compatibles con trombos. Tronco de la arteria pulmonar de 29 mm de diámetro. Corazón aumentado de tamaño, con relación VD/VI > 1. Calcificación del anillo mitral. Drenaje venoso anómalo, con una vena pulmonar superior izquierda que drena en el tronco venoso braquiocefálico ipsilateral. El resto de los grandes vasos mediastínicos de calibre y trayecto conservados. Placas de ateromas calcificadas en el arco aórtico, origen de los vasos supraaórticos y las arterias coronarias. No se observan linfonodos mediastínicos aumentados de tamaño. Superficies pleurales y pericardio sin alteraciones. Árbol traqueo-bronquial principal permeable. No se observan focos de condensación ni nódulos de carácter sospechoso. Esqueleto torácico sin lesiones traumáticas ni infiltrativas evidentes. Elementos metálicos de esternotomía continúos y electrodos epipericárdicos, sin variaciones. Elementos de osteosíntesis en el húmero izquierdo. Aumento de la densidad de las partes blandas de la mama derecha, con clips metálicos en el espesor del tejido mamario, asociado a tenues opacidades reticulares subpleurales periféricas en lóbulo superior derecho y lóbulo medio, compatibles con cambios post actínicos, que impresionan de menor cuantía en comparación con el examen previo.
IMPRESIÓN: Examen sin evidencias de tromboembolismo pulmonar. Cardiomegalia. Leve aumento de calibre del tronco de la arteria pulmonar. Ateromatosis coronaria, aórtica y de vasos supraaórticos. Cambios de aspecto post tratamiento mamarios derechos.